Informe de TC de tórax
Hallazgos: Examen técnicamente adecuado, con buena opacificación de la arteria pulmonar y sus ramas. No se observan defectos de llene en el árbol arterial pulmonar compatibles con trombos. Tronco de la arteria pulmonar de 26 mm de diámetro. Cámaras cardiacas con aumento de tamaño del ventrículo izquierdo, con relación VD/VI < 1. Placas de ateroma calcificado aórticas. Resto de los vasos mediastínicos sin alteraciones. No se observan linfonodos mediastínicos aumentados de tamaño. Superficies pleurales y pericardio sin alteraciones. Árbol traqueo-bronquial principal permeable, con mucus en el bronquio fuente derecho y segmentos proximales de los bronquios segmentarios. Traqueostomia permeable Pulmones adecuadamente insuflados, con imágenes de retículo liso, bilateral, simétrico, que puede estar en el contexto con signos de congestión pulmonar. Opacidades de relleno alveolar peribroncovasculares y subpleurales basales posteriores de predominio a derecha, que se asocian a áreas de vidrio esmerilado. Otras opacidades de relleno alveolar en el el segmento posterior del lóbulo superior derecho y en esegmento apico posterior del lóbulo superior izquierdo. Leve derrame pleural bilateral. Columna dorsal con cambios degenerativos.
Impresión: Examen sin evidencias de tromboembolismo pulmonar. Algunos signos de congestión pulmonar. Opacidades de relleno alveolar según lo descrito, que pueden ser de origen infeccioso. Leve derrame pleural bilateral. Ateromatosis aórtica